Informe de TC de tórax
Descripción de hallazgos: Árbol traqueo bronquial principal permeable. Atelectasia del lóbulo medio asociada a bronquiectasias varicosas. Nódulos pulmonares en el LSD de 4 mm (imagen 33), en el LII de 3 mm (imagen 101) y en el lóbulo superior izquierdo de 3 mm (imagen 61). Finas bandas subsegmentarias atelectásicas basales derechas. Superficie pericárdica sin alteraciones. Corazón de tamaño normal. Grandes vasos mediastínicos de calibre y trayecto conservado. Tronco de la arteria pulmonar mide 23 mm. Placas hipodensas irregulares de aspecto vulnerable en la aorta ascendente y en el arco aortico. No se observa linfonodos mediastínicos aumentados de tamaño. Linfonodo paratraqueal inferior derecho calcificado. Esqueleto torácico sin lesiones traumáticas ni infiltrativas. Espondilosis dorsal. Calcificaciones de los ligamentos supraespinosos. Proceso xifoideo bífido, como variante anatómica.
Impresión: Nódulos pulmonares bilaterales, de naturaleza indeterminada. Atelectasia del lóbulo medio. Ateromatosis aórtica